Descripción de hallazgos: Arbol tráqueo-bronquial principal permeable. No observo imágenes de condensación ni nódulos. Opacidades reticulares periféricas, de predominio basal, bilaterales, asociadas a bronquiectasias por tracción. Opacidades reticulares de aspecto cicatricial en relación a osteofitos en el aspecto anterior de los cuerpos vertebrales torácicos. Superficies pleurales lisas. Corazón de tamaño normal. Pericardio sin alteraciones. Grandes vasos mediastínicos de trayecto y calibre conservados. Linfonodo paratraqueal superior derecho aumentado de tamaño, mide 13 mm. Espondilosis dorsal.
Impresión diagnóstica: Signos de enfermedad pulmonar difusa con elementos de fibrosis, con patron de posible UIP. Adenopatía paratraqueal superior derecha.